TC de tórax
Descripción de hallazgos: Árbol tráqueo-bronquial principal permeable. Grandes vasos mediastínicos de trayecto y calibre normal. Pulmones bien insuflados, sin imágenes de condensación. Nódulo pulmonar de 3 mm en segmento anterior de LSD, sin cambios. Nódulo de 4 mm en segmento anterior de LSD, no visible en estudio previo. Nódulo de 3 mm en segmento superior de LII, no visible en estudio previo Nódulo calcificado de 7 mm en segmento apicoposterior de LSI, de aspecto benigno. No se observa derrame pleural. No se observa linfonodos mediastínicos aumentados de tamaño. Corazón de tamaño normal. Cambios postquirúrgicos en esófago distal.
Impresión: Nódulos pulmonares de naturaleza indeterminada, dos de los cuales no eran visibles en estudio previo.